TC de tórax
Descripción de hallazgos: Se observa neumomediastino y signos de edema del tejido adiposo, con un pequeño nivel hidroaereo, no categórico de colección. Linfonodos mediastínicos aumentados de tamaño, alcanzando un diámetro de hasta 2 cm a nivel pretraqueal. Aumento del tamaño cardiaco a expensas del ventrículo izquierdo. Válvulas protésicas aortica y mitral. Aorta de trayecto y calibre habitual. Árbol traqueobronquial principal permeable, con tubo endotraqueal bien situado, que presenta su extremo distal a 4.5 cm de la carina. Derrame pleural bilateral, moderado a derecha y leve a izquierda, asociada a condensación de ambos lóbulos inferiores, mayor a derecha. Leve neumotórax bilateral. El lóbulo superior presenta algunos focos de atenuación en vidrio esmerilado, que pudiesen corresponder a pequeño foco de relleno alveolar parcial.
Impresión: Los hallazgos descritos a nivel del mediastino, son compatibles con cambios post quirúrgicos, sin evidencias categóricas de mediastinitos. Los focos e condensación de los lóbulos inferiores, así como los focos de atenuación en vidrio esmerilado son hallazgos inespecíficos, pudiendo corresponder entre otras posibilidades a focos infecciosos.